Tomografía computada de tórax

Hallazgos:
Árbol traqueo-bronquial principal permeable. Se mantienen de similar tamaño y densidad los focos de condensación bilaterales, de predominio periférico. No se han agregado nuevos focos de condensación ni opacidades en vidrio esmerilado. Resolución del derrame pleural derecho, persistiendo actualmente derrame laminar a izquierda. Corazón de tamaño normal. No se observa derrame pericárdico. Grandes vasos mediastínicos de calibre normal. Ateromatosis aórtica y de troncos arteriales supraórticos. Adenopatías mediastínicas subcarinales y subaórtica de similar tamaño. Esqueleto torácico sin lesiones de aspecto agresivo. Ha disminuido el edema difuso en el tejido adiposo de la pared torácica y abdominal.

Impresión diagnóstica:
Control de neumonía multifocal, sin cambios significativos. Derrame pleural izquierdo residual. Ateromatosis aórtica y supraórtica.